INFORME DE TC DE TÓRAX

DESCRIPCIÓN DE HALLAZGOS:
Se logra adecuado contraste a nivel de arteria pulmonar y ramas segmentarias. No observándose defectos de llene sugerentes de trombos a este nivel. Se identifica pequeño defecto de llenado en relación a la vena yugular derecha. Catéter venoso central subclavio izquierdo con extremo distal en aurícula derecha. Linfonodos cervicales levemente aumentados de tamaño. Linfonodo paratraqueal derecha de 10 mm. Árbol tráqueo-bronquial principal permeable. Pulmones hipoinsuflados, sin imágenes de condensación ni nódulos mayores de 4 mm. Algunas áreas con atenuación en vidrio esmerilado bilaterales, mayor en LSD. Banda atelectásica basal izquierda. Derrame pleural bilateral, moderado a derecha y leve a izquierda Grandes vasos mediastínicos de trayecto normal. Tronco de la arteria pulmonar alcanza los 32 mm. Dilatación de las venas pulmonares periféricas hacia las bases. Leve o moderado derrame pericárdico. Corazón aumentado de tamaño a expensas de las cámaras derechas.

IMPRESIÓN DIAGNÓSTICA:
Signos de hipertensión pulmonar severa con sobrecarga de cavidades derecha. Derrame pleural bilateral. Derrame pericárdico. Trombosis parcial de la vena yugular derecha.